Informe de TC de tórax
Hallazgos: Tráquea y bronquios principales permeables. Atelectasia cicatricial del lóbulo superior derecho asociado a dilatación bronquial Pequeños nódulos pulmonares bilaterales sin cambios con respecto a estudio previo. Bronquiectasias en el lóbulo inferior derecho asociado a disminución de densidad del parénquima pulmonar en el segmento superior, compatible con una enfermedad obstructiva de la vía aérea distal. Superficies pleurales normales. Gran vasos de configuración y calibre conservado. Calcificaciones parietales aórticas. Corazón de tamaño normal. linfonodos mediastínicos e hiliares sin cambios. Dilatación de arterias bronquiales para el lóbulo superior derecho.
Impresión: Atelectasia cicatricial parcial del lóbulo superior derecho y bronquiectasia en el lóbulo inferior de este mismo lado con aspecto de secuela de tuberculosis. Nódulos pulmonares sin cambios con respecto a examen de 2011, de aspecto tomográfico benigno (estables por más de dos años).